Tomografía computada de tórax
Hallazgos: Árbol tráqueo-bronquial principal permeable. Grandes vasos mediastínicos de trayecto y calibre normal. Pulmones bien insuflados, sin imágenes de condensación. Nódulo sólidos de 3 mm en el segmento basal posterior del lóbulo superior derecho, de 4 mm en el segmento superior del lóbulo inferior derecho y nódulo sólido de base pleural en el segmento basal anteromedial izquierdo. No se observa derrame pleural. No se observa linfonodos mediastínicos aumentados de tamaño. Corazón de tamaño normal. Lesiones líticas vertebrales lumbares y vertebral en el cuerpo de T7
Impresión: Nódulos pulmonares de naturaleza indeterminada. Lesiones líticas vertebrales.